TC de tórax
Hallazgos: Se logra adecuado contraste a nivel de arteria pulmonar y ramas segmentarias. No se observan defectos de llene sugerentes de trombos. Arteria pulmonar a nivel de la bifurcación aumentada de calibre, mide 38mm, con prominencia de arterias pulmonares principales y afinamiento y tortuosidad de sus ramas periféricas. La aorta ascendente mide 30mm y su porción descendente 20mm. Cayado de vena ácigos prominente, mide 13mm. Cámaras cardiacas de tamaño normal, sin desviación de septo y con relación VD/VI menor a 1. Árbol tráqueo-bronquial principal permeable. Grandes vasos mediastínicos de trayecto y calibre normal. Pulmones moderadamente insuflados, bandas atelectásicas subsegmentarias en ambos lóbulos inferiores. No se observan nódulos pulmonares. Leve derrame pleural, mayor a izquierda. No se observa linfonodos mediastínicos aumentados de tamaño.
Impresión: Examen sin signos sugerentes de tromboembolismo pulmonar. Leve derrame pleural bilateral asociado a atelectasia pasiva adyacente. Aumento de calibre del tronco de la arteria pulmonar sospechosos de hipertensión pulmonar.